Informe de TC de tórax
Hallazgos: Árbol traqueo-bronquial principal permeable. No se observa imágenes de condensación. Pequeños nódulos pulmonares calcificados bilaterales, benignos. Leve enfisema pulmonar paraseptal y moderado enfisema centrolobulillar, asociado a extensas áreas de vidrio esmerilado y algunos quistes. El compromiso es homogéneo, de predominio basal y periférico, asimétrico por predominio a derecha al derecha; en los lóbulos inferiores se observa bronquiectasias y bronquiolectasias por tracción especialmente a izquierda, de similar magnitud en comparación con estudio previo. No se observa derrame pleural ni neumotórax. Superficies pleurales y mediastínica sin alteraciones. Grandes vasos mediastínicos de calibre y trayecto normal. Placas ateromatosas calcificadas del arco aórtico y aorta descendente. Corazón de tamaño normal. Adenopatía prevascular derecha de 11 mm, sin cambios. No se observa lesiones óseas destructivas.
Impresión: Enfisema pulmonar y signos de enfermedad pulmonar difusa con predominio de vidrio esmerilado y algunas áreas de fibrosis basal, posiblemente en relación con hábito tabáquico (neumonía intersticial descamativa). Adenopatía prevascular, sin cambios. Ateromatosis aórtica.